Descripción de hallazgos:
Tráquea y vía aérea central permeable. En la región central del segmento superior del lóbulo inferior derecho, adyacente a los bronquios subsegmentario lateral y a la rama lobar inferior de la arteria pulmonar, persiste un nódulo espiculado de 12 mm. (imagen 87), que no ha variado significativamente respecto a control previo. En el segmento apical del lóbulo superior derecho persiste un nódulo subpleural de 4 mm. (imagen 25). Bandas parenquimatosas retráctiles subpleurales en lóbulo superior derecho y lóbulo inferior izquierdo de aspecto residual. Corazón y grandes vasos mediastínicos de calibre y trayecto normal, no observo linfonodos mediastínicos mayores de 10 mm. No hay derrame pleural ni pericárdico. Finas calcificaciones del arco aórtico. Corazón de tamaño normal. No se demostró lesiones óseas.

Impresión diagnóstica:
Nódulo de aspecto sospechoso parahiliar derecho, persistente con respecto a estudio previo, se sugiere su estudio histológico. Pequeño nódulo indeterminado en el lóbulo superior derecho.